Descripción de hallazgos: Árbol traqueo-bronquial principal permeable. Parénquima pulmonar sin imágenes de condensación. Opacidades reticulares intralobulillares bilaterales periféricas, de predominio en ambas bases pulmonares, con algunas bronquielectasias, y tenue vidrio esmerilado asociados. No se observan fenómenos de panalización. Nódulo de 5 mm de aspecto indeterminado en el segmento superior del LID (imagen 87) y otro de 3 mm, en el anterior del LSD (imagen 65) Nódulo calcificado de 2 mm en segmento anterior del LSI, benigno Corazón de tamaño normal. No se observa derrame pericárdico. Grandes vasos mediastínicos de trayecto y calibre normales Linfonodos paratraqueales derechos, subaorticos y subcarinales de hasta 10 mm. Pequeña hernia hiatal por deslizamiento. No se observa derrame pleural. Esqueleto torácico sin lesiones óseas destructivas.
Impresión: Enfermedad pulmonar difusa fibrótica con patrón de posible UIP. Pequeños nódulos pulmonares derechos de aspecto indeterminado. Pequeña hernia hiatal por deslizamiento.